Hallazgos:
Árbol tráqueo-bronquial principal permeable. Grandes vasos mediastínicos de trayecto y calibre normal. Pulmones bien insuflados, sin sombras de condensación 2 nódulos lineales subpleurales a derecha en relación a cisura mayor y menor. Nódulo poligonal de 4 mm basal lateral LID No se observa derrame pleural. No se observa linfonodos mediastínicos aumentados de tamaño. Corazón de tamaño normal.

Impresión:
Pequeños nódulos de aspecto benigno.